Informe de TC de tórax
Hallazgos: Artefacto de movimiento respiratorio, que degrada la calidad de la imagen. Adecuado contraste de arteria pulmonar y ramas principales. No se observa defectos de llene sugerentes de trombos. Tronco de la arteria pulmonar aumentado de calibre hasta 39 mm. Corazón aumentado de tamaño, especialmente a expensas de las cavidades derechas, relación VD- VI mayor a 1. Moderado a severo derrame pericárdico, con densidad líquida y bolsillo mayor de 27 mm y realce de las hojas del pericardio. Aorta torácica de calibre normal. Linfonodos mediastínicos y supraclaviculares bilaterales menores de 10 mm. Vía aérea principal permeable. No se observa focos de condensación ni nódulos pulmonares sospechosos. Patrón de atenuación en mosaico pulmonar bilateral secundario con mayor probabilidad a HTP. No se observa derrame pleural. Aumento de tamaño de la glándula tiroides. Marcado aumento de tamaño del hígado y del bazo. Alteración del esqueleto torácico, con aumento difuso de su densidad.
Impresión: Examen sin evidencias de tromboembolia pulmonar. Signos tomográficos de hipertensión pulmonar. Cardiomegalia, con dilatación de cavidades derechas. Moderado derrame y cambios inflamatorios del pericardio. Hepatoesplenomegalia.